TC DE TÓRAX

HALLAZGOS:
Adecuada opacificación de la arteria pulmonar y sus ramas principales. No se identifican defectos de llene en el árbol arterial bronquial sugerentes de tromboembolismo pulmonar. Tronco de la arteria pulmonar mide 27 mm. Corazón de tamaño global normal, con adecuada relación del VD y VI. Pericardio fino, sin derrame. No se observa derrame pleural. Aorta torácica de calibre normal en todos sus segmentos, con placas ateromatosas mixtas en el arco y aorta descendente. Troncos supraaórticos elongados con unas placas en origen de la arteria subclavia izquierda. Vía aérea central principal permeable. Engrosamiento bronquial difuso. Bronquio traqueal para el lóbulo superior derecho. No se aprecian focos de condensación. Bandas atelectásicas en ambos lóbulos inferiores, asociadas algunas a leve dilatación bronquial. Opacidades parenquimatosas en banda y retráctiles en lóbulo superior izquierdo asociadas a bronquiectasias varicosas y diminución de volumen, de aspecto cicatricial Sin embargo, en relación a estas bandas, se identifica una lesión sólida de morfología nodular y de contornos algo lobulados, que mide aproximadamente 12 x 12 mm (imagen 95). No se identifican otros nódulos pulmonares mayores de 5 mm. Leve patrón de atenuación en mosaico. No identifico linfonodos mediastínicos ni hiliares mayores de 10 mm. Esqueleto torácico sin lesiones infiltrativas evidentes. Cambios degenerativos en columna dorsal. Pequeña hernia hiatal por deslizamiento. Tiroides aumentada de tamaño y de aspecto heterogéneo, con nódulos hipodensos y calcificaciones. Vía venosa subclavia izquierda, con extremo distal en vena cava superior. Lesiones nodulares en el plano del tejido celular subcutáneo de la región dorsal derecha de hasta 25 mm.

IMPRESIÓN:
Estudio negativo para tromboembolismo pulmonar. Cambios de aspecto cicatricial y bronquiectasias en lóbulo superior izquierdo. Nódulo sólido izquierdo de naturaleza indeterminada. Ateromatosis aórtica y de troncos supraaórticos. Bocio nodular. Hernia hiatal. Lesiones nodulares en el plano del tejido celular subcutáneo dorsal derecho, que pudiera ser mejor caracterizadas con ecografía.